INFORME DE TC DE TÓRAX

HALLAZGOS:
Tráquea y bronquios principales permeables. Bronquiectasias cilíndricas bilaterales, con mayor compromiso del lóbulo superior, especialmente a derecha. Esto se asocia a atelectasia parcial de los lóbulos superiores y focos de engrosamiento pleural apicales, de aspecto cicatricial. Atelectasias subsegmentarias bibasales. Pequeños focos de condensación nodulares, de distribución predominantemente periférica parcheados bilaterales. Patrón en mosaico pulmonar bilateral. Algunos micronódulos centrolobulillares de predominio en lóbulos superiores, presentes en examen previo. Leve derrame pleural bilateral. Placas pleurales calcificadas, en mayor cuantía a derecha. Pericardio sin alteraciones. Corazón de aumentado de tamaño. Leve derrame pericárdico. Grandes vasos mediastínicos de trayecto normales. Aumento de calibre del tronco de la arteria pulmonar, mide 40 mm. La aorta ascendente mide 41 mm. Calcificaciones parietales de arterias coronarias y aorta. No se observa linfonodos mediastínicos mayores de 10 mm en su diámetro menor. Esqueleto torácico sin lesiones traumáticas ni infiltrativas evidentes. Aumento de la cifosis dorsal. Catéter subclavio derecho con su extremo en la aurícula derecha. Tiroides heterogénea.

IMPRESIÓN:
Pequeños focos de condensación nodulares bilaterales. Considerar etiología inflamatoria. Bronquiectasias y cambios de aspecto secuelar pulmonares bilaterales. Pueden corresponder a cambios post TBC. Placas pleurales calcificadas sin cambiosy leve derrame pleural bilateral. Signos de hipertensión pulmonar. Ateromatosis aortocoronaria y dilatación de aorta ascendente. Cardiomegalia y leve derrame pericárdico.